Hallazgos:
Vía aérea principal permeable. Tubo traqueal con extremo distal a 35 mm de la carina. Derrame pleural bilateral moderado, mayor a derecha, con densidad de agua, sin signos de loculación. Atelectasia completa del lóbulo inferior derecho y parcial del lóbulo inferior izquierdo. No se observa focos de condensación. Pequeño quiste aéreo subpleural de 7 mm en el lóbulo superior derecho. No se observa neumotórax. Grandes vasos mediastínicos permeables y de calibre conservado. Dilatación de venas mamarias internas a derecha. Corazón de tamaño normal, no se observa derrame pericárdico. Linfonodo paracardíaco derecho de 11 mm y mamarios internos derechos de hasta 7 mm. Sin lesiones óseas de carácter agresivo. Sonda enteral avanzada a abdomen. Catéter epicutáneo derecho con extremo en aurícula derecha y catéteres yugulares internos, con extremo en vena cava superior.

Impresión:
Derrame pleural bilateral moderado mayor a derecha.